Descripción de hallazgos:
Vía aérea principal permeable. No se identifica focos de condensación ni nódulos pulmonares mayores de 3 mm. Superficies pleurales y pericardio sin alteraciones. Corazón de tamaño normal. Grandes vasos mediastínicos de trayecto y calibre normal. Ateromatosis calcificada aortica y de troncos supraaórticos. No se observa linfonodos mediastínicos aumentados de tamaño. Esqueleto torácico sin lesiones infiltrativas.

Impresión:
Examen sin evidencia de diseminación torácica de primario conocido. Ateromatosis calcificada aortica y de troncos supraaórticos.